Antecedentes clínicos de Ca de tiroides en etapificación. Hallazgos. Tráquea y bronquios de calibre normal, permeables. Pequeños nódulos indeterminado de 2 mm en segmentos superiores de los lóbulos inferiores . Banda atelectásica subsegmentaria en lóbulo medio y língula. No hay evidencias de derrame pleural. Corazón de tamaño normal. Arteria pulmonar de calibre conservado. Aorta de calibre y trayecto normales. Vena cava superior y tronco vasculares supraaórticos calibres normales. No se identifican adenopatías mediastínicas ni axilares. Linfonodos cervicales bajos a derecha de hasta 12 mm, no caracterizables en el presente estudio. Discreto ascenso de la unión esofagogástrica, con caracteres de hernia. Cambios post quirúrgico de tiroidectomía reciente con alteración en la densidad los planos cervicales anterior. No se identifican lesiones óseas. Diminución difusa coeficiente atenuación hepático.

IMPRESIÓN DIAGNÓSTICA:
Control Ca de tiroides operado. Pequeños nodulos pulmonares inespecificos. Adenopatías cervicales inferiores derechas (grupo IV). Discreta hernia del hiato por deslizamiento. Esteatosis hepática difusa.